HALLAZGOS: Persiste engrosamiento difuso de pared anterior y lateral de la tráquea y los bronquios principales, los que generan estenosis del lumen traqueal y de ambos bronquios principales. Durante la adquisición dinámica en espiración se mostró colapso de ambos bronquios principales y del lumen de la tráquea, con lumenes efectivos de 1 a 2 mm.. Ocupación del lumen de algunos bronquios segmentarios por material mucoso. Nódulos calcificados en el LII sin cambios. Corazon de tamaño normal. Grandes vasos mediastínicos de trayecto y calibre normales. Cánula de traqueostomía bien posicionada.
IMPRESIÓN DIAGNÓSTICA: Control de policondritis recidivante, que muestra persistencia y engrosamiento de la pared traqueo-bronquial con colapso de traquea y bronquios principales en espiración.